Hallazgos: Tráquea y bronquios permeables, de calibre normal. Focos de relleno alveolar y vidrio esmerilado en ambos pulmones, asociado a dilatación bronquial con aspecto de un compromiso infeccioso. No se observan nódulos pulmonares. Leve derrame pleural bilateral. Grandes vasos mediastínicos de trayecto y calibre conservado. Corazón de tamaño normal. Pericardio sin alteraciones. Linfonodos hiliares y mediastínicos levemente aumentados de tamaño. Vía venosa con extremo en vena cava superior.
Impresión diagnóstica: Examen sin hallazgos sugerentes de diseminación secundaria en el tórax. Focos de condensación y vidrio esmerilado bilateral de aspecto de un compromiso infeccioso. Leve derrame pleural bilateral.